Tomografía computada de tórax
Hallazgos: Tráquea y bronquios principales permeables, de calibre normal. Parénquima pulmonar de volumen y arquitectura normales, no se demostró nódulos sospechosos. No hay derrame pleural ni pericárdico. Corazón y vasos del mediastino de calibre y trayecto normales, no observo adenopatías mediastínicas. No hay derrame pleural ni pericárdico. No se demostró lesiones óseas.
Impresión: Sin evidencia de diseminación neoplásica intratorácica.